Informe de TC de tórax
Hallazgos: Árbol traqueo bronquial principal permeable. Corazón de tamaño normal. No se observa derrame pericárdico. Aorta y troncos supraaórticos principales de calibre conservado. Ateromatosis cálcica de aorta y arterias coronales. Linfonodos mediastínicos no mayores de 10 mm. Se observan bronquiectasias quísticas que comprometen todos los segmentos del lóbulo inferior izquierdo, asociado a imágenes de impactación mucosa de la vía aérea. Atelectasia del segmento lingular inferior con bronquiectasias en su espesor. Escasas bronquiectasias distales en el lóbulo medio. Además, se identifican opacidades nodulares centrolobulillares algunas de ellas con morfología de árbol en brote a nivel segmento lateral de lóbulo medio derecho y segmentos basales del lóbulo inferior izquierdo. No identifico derrame pleural ni neumotórax. En los cortes altos del abdomen se identifican imágenes densas en el interior de la vesícula biliar, compatibles con litiasis, la mayor de la cuales mide 13 mm de diámetro. El examen en ventana ósea no evidencia alteraciones relevantes que consignar. Pequeña hernia hiatal por deslizamiento.
Impresión: Bronquiectasias de predominio en el lóbulo inferior izquierdo y língula asociado a “árbol en brote” que corresponde a impactación mucosa de la vía aérea distal o bronquiolitis infecciosa. Colelitiasis.